Informe de TC de tórax
Antecedentes clínicos: Tumor renal derecho.
Hallazgos: Tráquea y bronquios principales permeables. Estructuras vasculares mediastínicas de trayecto y calibre normales. Pequeños nódulos en el lóbulo medio, el mayor de 4 m de diámetro (imagen 195), sin cambios con respecto a examen del 2008. Escasas imágenes de enfisema paraseptal en los lóbulos superiores. Grandes vasos mediastínicos de trayecto y calibre normales. Corazón de tamaño normal. Calcificaciones en arterias coronaria. Puentes coronarios. Puente vascular en la pared torácica derecha desde la arteria subclavia derecha.
Impresión diagnóstica: Control Tu renal, sin evidencias de diseminación intratorácica de su enfermedad de base. Pequeños nodulos pulmonares en lobulo medio con criterios de benignidad (estables desde el 2008). Enfisema paraseptal leve.